Tomografía computada de tórax
Descripción de hallazgos: Árbol traqueo bronquial principal permeable. Parénquima pulmonar sin imágenes de condensación ni nódulos mayores de 4 mm. Corazón de tamaño normal. No se observa derrame pericárdico. Grandes vasos mediastínicos de trayecto y calibre normales. Algunas placas parietales calcificadas de la aorta y sus ramas coronarias. No se observa linfonodos mediastínicos aumentados de tamaño. Pequeña hernia hiatal por deslizamiento. No se observa derrame pleural. Esqueleto torácico sin evidencias de lesión destructiva. Cambios post quirúrgicos de nefrectomía derecha. Vesícula biliar con cálculo calcificado de aproximadamente 10 mm en su interior.
Impresión: Examen sin evidencias de diseminación intratorácica de primario conocido. Pequeña hernia hiatal por deslizamiento. Colelitiasis. Ateromatosis aortocoronaria.